TOMOGRAFÍA COMPUTADA DE TÓRAX

DESCRIPCIÓN DE HALLAZGOS:
Examen técnicamente adecuado, con buena opacificación de la arteria pulmonar y ramas principales. No se observan defectos de llene sugerentes de trombos. Tronco de la arteria pulmonar de calibre normal, mide 26 mm a nivel de la bifurcación. Cámaras cardiacas de tamaño normal, sin desviación de septo y con relación VD/VI menor a 1. Calcificaciones en el plano valvular aórtico. Ateromatosis calcificada de vasos coronarios. No se observa derrame pericárdico. Grandes vasos mediastínicos de trayecto y calibre normales. Árbol tráqueo-bronquial principal permeable. No se observan imágenes de condensación. Opacidades nodulares de hasta 7 mm en los segmentos posterior del lóbulo superior derecho, lateral del lóbulo medio y superior del lóbulo inferior ipsilateral. Atelectasia subsegmentaria en segmento basal anteromedial del lóbulo inferior izquierdo. No se identifica derrame pleural ni neumotórax. No se observan linfonodos mediastínicos aumentados de tamaño. Esqueleto torácico sin lesiones de aspecto agresivo.

IMPRESIÓN DIAGNÓSTICA:
Examen sin evidencia de tromboembolismo pulmonar. Opacidades nodulares pulmonares derechas de probable origen inflamatorio - Infeccioso. Ateromatosis calcificada de vasos coronarios. Calcificaciones en el plano valvular aórtico.